Descripción de hallazgos: Se obtiene contraste adecuado de la arteria pulmonar y sus ramas. El tronco de la arteria pulmonar se observa de calibre normal. No se observa defectos de llene sugerentes de trombos. Aumento de tamaño del corazón a expensas del ventrículo izquierdo. Neumotórax marginal a derecha. Atelectasia parcial del lóbulo inferior izquierdo, con bronquio permeable y con dilatación de las estructuras bronquiales central y periférica la que